Informe de TC de tórax
Antecedentes clínicos: Hernia versus relajación diafragmática. Se compara con estudios del año 2015 y 2016.
Hallazgos: Tráquea y bronquios permeables, de calibre normal. Bandas atelectásicas subsegmentarias basales derechas. No se observan focos de condensación o nódulos mayores de 3 mm. Pequeño granuloma calcificado izquierdo. Arteria pulmonar de calibre conservado. Aorta torácica trayecto y calibre normal. Placas de ateroma en la pared aórtica. Corazón de tamaño normal. No se observan adenopatías hiliares o mediastínicas. Dilatación del sistema de la ácigos y hemiácigos secundario a estenosis de vena cava inferior. En la región posterior del hemidiafragma derecho se observa un defecto a través del cual se observa ascenso de tejido adiposo y parte del riñón derecho, compatible con una hernia a este nivel. No se observan signos de complicación y que no presenta cambios al comparar con estudio previo. Atelectasia pasiva pulmonar adyacente. Nódulo tiroideo descrito previamente, sin cambios significativos. Estructura ósea sin lesiones destructivas
Impresión diagnóstica: Hernia diafragmática posterior derecha con ascenso de tejido adiposo y parcial del riñón derecho, sin signos de complicación y sin cambios significativos al comparar con estudios previos. Atelectasias subsegmentarias basales derechas. Bocio nodular.